Informe de TC de tórax
Hallazgos: Árbol tráqueo-bronquial principal permeable. No se observa imágenes de condensación ni nódulos sospechosos. Superficies pleurales y pericardio sin alteraciones. Corazón de tamaño normal. Discreta ateromatosis aórtica. No se observa linfonodos mediastínicos aumentados de tamaño. Grandes vasos mediastínicos de calibre y trayecto normal. Esqueleto torácico sin lesiones traumáticas ni infiltrativas evidentes. Reservorio con catéter venoso central izquierdo, con extremo distal en vena cava superior.
Impresión: Examen sin evidencias de diseminación intratorácica de patología de base.